Tomografía computada de tórax

Hallazgos:
Árbol tráqueo-bronquial principal permeable. Grandes vasos mediastínicos de trayecto y calibre normal. Ateromatosis cálcica aórtica y de arterias coronarias Pulmones bien insuflados, sin imágenes de condensación. Pequeñas bandas atelectásicas subsegmentarias bibasales. Localización Tamaño Tipo Número Segmento anterior LSD 2mm Sólido 5 Segmento posterior LSD 2mm Sólido 1 Segmento apicoposterior LSI 2mm Sólido 3 Segmento basal lateral LII 2mm Calcificado 1 Segmento basal lateral LII 2mm Sólido 1 Segmento lateral LM 9mm Sólido 1 No se observa derrame pleural. No se observa linfonodos mediastínicos aumentados de tamaño. Corazón de tamaño normal.

Impresión diagnóstica:
Nódulos pulmonares bilaterales de naturaleza indeterminada. Ateromatosis aórtica y de arterias coronarias